TC de tórax
Hallazgos: Árbol traqueo-bronquial principal permeable, con algunas secreciones bronquiales y fenómenos de impactación mucosa bilateral, más acentuadas en bronquios segmentarios y ramas subsegmentarias basales del lóbulo inferior izquierdo. Atelectasias lineales y en banda subsegmentarias basales izquierdas, con de morfología pseudonodular, que no ha variado. No se observan focos de condensación. Nódulos pulmonares bilaterales menores de 3 mm, algunos calcificados, sin cambios. No han aparecido nuevos nódulos. Superficies pleurales y pericardio sin alteraciones. Corazón de tamaño normal. Grandes vasos mediastínicos de calibre y trayecto normales. Discreta ateromatosis calcificada aortocoronaria. No se identifica linfonodos mediastínicos aumentado de tamaño. No se observa lesiones óseas destructivas ni infiltrativas en el esqueleto torácico.
Impresión diagnóstica: Nódulos pulmonares bilaterales, sin cambios. Nódulos calcificados, benignos. Ateromatosis calcificada aortocoronaria. Numerosas imágenes de impactación mucosa de la vía aérea. Resto del estudio sin cambios.